Tomografía computada de tórax

Hallazgos:
Árbol traqueo-bronquial principal permeable. No se identifican imágenes de condensación ni nódulos pulmonares de aspecto sospechoso. Pequeño nódulo de 2 mm en el segmento anterior de lóbulo superior derecho, inespecífico. Superficies pleurales y pericardio sin alteraciones. Grandes vasos mediastínicos de calibre y trayecto conservados. Corazón de tamaño normal. No identifico linfonodos mediastínicos ni hiliares aumentadas de tamaño. Esqueleto torácico sin lesiones de aspecto destructivo ni infiltrativo evidentes.

Impresión diagnóstica:
Examen sin hallazgos patológicos significativos.